Informe de TC de tórax
Hallazgos: Se logra adecuado contraste a nivel de arteria pulmonar y ramas segmentarias. No se observan defectos de llene sugerentes de trombos. Arteria pulmonar a nivel de la bifurcación de calibre normal. Cámaras cardiacas de tamaño normal Árbol tráqueo-bronquial principal permeable. Troncos supraaórticos de calibre normal, origen independiente de la vertebral izquierda, y origen mas distal y vertical a lo habitual de la subclavia izquierda. Aorta ascendente mide de 26 mm, descendente de 26 mm. Distal al cayado presenta una zona estenótica alcanzando un diámetro menor de 15 mm. Zona preestenótica de 19 mm y posestenótica de 26 mm. No se observa circulación colateral. Pulmones bien insuflados, sin imágenes de condensación ni nódulos. No se observa derrame pleural. No se observa linfonodos mediastínicos aumentados de tamaño. vena cava superior izquierda persistente, drena a rama del seno coronario.
Impresión diagnóstica: Coartación aortica tipo postductal, con leve estenosis residual, sin circulación colateral.